TOMOGRAFÍA COMPUTADA DE TÓRAX

HALLAZGOS:
Se obtuvo buena representación del tronco y las ramas de la arteria pulmonar mediante la inyección del medio de contraste, no observando defectos de llene hasta el nivel segmentario. El tronco de la arteria pulmonar es de calibre normal. La relación de diámetro entre el ventrículo derecho y ventrículo izquierdo es menor a 1. Nódulo pulmonar de 5 mm en el segmento lateral del lóbulo medio, y otros cinco nódulos de 4 a 5 mm. en el segmento apicoposterior del lóbulo superior izquierdo. Condensación atelectásica en la porción dependiente de ambos campos pulmonares, mayor a izquierda. Tráquea y bronquios principales permeables. Como variante anatómica se observa un bronquio traqueal para el lóbulo superior derecho. Derrame pleural bilateral, encapsulado en la región superior izquierda. En el mediastino se observan múltiples adenopatías en ubicación paratraqueal inferior, periesofágica, prevascular y periaórtica bilateral. Extensas adenopatías confluentes en las regiones axilares, de hasta 4 cm. El tubo traqueal bien posicionado. Sondas enteral por esófago torácico con extremo distal dirigido hacia abdomen.

IMPRESIÓN:
Extensas adenopatías mediastínicas y en ambas regiones axilares. Múltiples nódulos pulmonares no calcificados de aspecto tomográfico indeterminado. Examen negativo para TEP. Derrame pleural de leve cuantía bilateral, con signos de encapsulamiento a izquierda. Bronquio traqueal del LSD.